DESCRIPCIÓN DE HALLAZGOS: Examen técnicamente adecuado, con buena opacificación de la arteria pulmonar y sus ramas. No se observan defectos de llene en el árbol arterial pulmonar compatibles con trombos. Tronco de la arteria pulmonar de 33 mm de diámetro, con relación Aorta / Arteria pulmonar menor de 1. Cámaras cardiacas de tamaño conservado, con relación VD/VI < 1. Calcificaciones en vasos coronarios. Restantes grandes vasos mediastínicos sin alteraciones evidentes. Aorta torácica ascendente mide 39 mm. No se observan linfonodos mediastínicos aumentados de tamaño. Superficies pleurales y pericardio sin alteraciones. Árbol traqueo-bronquial principal permeable. No se observan imágenes de condensación. Algunos pequeños nódulos menores de 3 mm, inespecíficos. Secuelas de fracturas en los arcos costales posteriores de la 7ª a la 9ª costillas derechas. Lóbulo tiroideo izquierdo aumentado de tamaño, de aspecto heterogéneo, con un nódulo que muestra pequeñas calcificaciones.
IMPRESIÓN DIAGNÓSTICA: Examen sin evidencias de tromboembolismo pulmonar. Ateromatosis de vasos coronarios. Dilatación del tronco de la arteria pulmonar. Secuelas de fracturas costales derechas. Nódulo tiroideo izquierdo, que se sugiere evaluar con ecografía.